Tomografía computada de tórax

Descripción de hallazgos:
Árbol traqueo-bronquial principal permeable. Pulmones bien insuflados. No se observa imágenes de condensación. Nódulos pulmonares presentes en examen previo: uno de 4 mm apical (imagen 31) de LSD, de 6.5 mm en segmento basal anterior (imagen 157) de LID. Opacidad nodular de 14 mm en segmento basal posterior (imagen 223) de LII. Todos de igual tamaño respecto a examen previo. Superficie pericardica y pleural sin alteraciones. Corazón de tamaño normal. Grandes vasos de calibre y trayecto normales. Placas de ateroma calcificada en aorta, tronco braquiocefálico y en coronaria izquierda. No se observan linfonodos mediastínicos de tamaño aumentado. Espondilosis dorsal multisegmentaria. No se observan lesiones óseas traumáticas ni destructivas. Lesión hepática hipodensa de 20 mm de bordes definidos en segmento V-VI

Impresión diagnóstica:
Nódulos pulmonares de origen inespecífico, sin variación. Ateromatosis aortica, supra-aórtica y coronaria. Lesión focal hepática de aspecto quístico.